INFORME DE TC DE TÓRAX
HALLAZGOS: Árbol traqueo-bronquial principal permeable. Pulmones adecuadamente insuflados, sin imágenes de condensación ni nódulos. Superficies pleurales y pericardio sin alteraciones. Corazón de tamaño normal. Grandes vasos mediastínicos de trayecto y calibre normales. No se observan linfonodos mediastínicos aumentados de tamaño. Cambios postquirúrgicos a nivel del esófago, anastomosis esófago-enteral con elementos de sutura metálicos sin alteraciones.
IMPRESIÓN: Examen sin hallazgos sugerentes de diseminación secundaria en el tórax.